Hallazgos: El tronco de la arteria pulmonar y sus ramas se contrasta adecuadamente. No se identifica defectos de llenado endoluminales. El tronco de la arteria pulmonar mide 24 mm de diámetro. Relación ventrículo derecho-ventrículo izquierdo menor a 1. Corazón aumentado de tamaño. No se identifica derrame pericárdico. Aorta torácica con algunas calcificaciones parietales. No se identifica linfonodos mediastínicos mayores a 10 mm de diámetro. Parénquima pulmonar sin alteraciones. No se identifica derrame pleural.
Impresión: Examen negativo para TEP. Cardiomegalia. Ateromatosis cálcica aórtica.